INFORME DE TC DE TÓRAX

HALLAZGOS:
Leve ascenso diafragmático izquierdo. Vía aérea principal permeable con algunas secreciones traqueales. Engrosamiento bronquial difuso. No se observa focos de condensación. Nódulo pulmonar sólido de 9 mm con calcificación central en segmento superior del lóbulo inferior izquierdo (imagen 134), benigno. Nódulo sólido parcialmente calcificado en la periferia de 7 mm en segmento apical del lóbulo superior derecho (imagen 73), también de aspecto benigno. No se observa nódulos sospechosos. Banda atelectásica en lóbulo inferior izquierdo. Superficies pleurales y pericardio sin alteraciones. Grandes vasos mediastínicos de calibre conservado. No se observan linfonodos mediastínicos mayores de 10 mm. No se observan lesiones óseas destructivas en el esqueleto torácico.

IMPRESIÓN:
Sin hallazgos de significado patológico.